TC DE TÓRAX
DESCRIPCIÓN DE HALLAZGOS: En el territorio vascular pulmonar no se observan defectos de llene que sugieran trombos. El tronco de la arteria pulmonar de calibre normal. Corazón de tamaño normal. La relación VD - VI es menor de 1. Aorta torácica de trayecto y calibre conservado. Placas de ateroma en la pared aórtica y en arterias coronarias. No se observan adenopatías hiliares o mediastínicas. Tráquea y bronquios permeables, de calibre conservado. Bandas atelectásicas subsegmentarias bibasales. No se observan focos de condensación ni nódulos sospechosos. No se observa derrame pleural.
IMPRESIÓN: Examen sin hallazgos sugerentes de tromboembolismo pulmonar. Aterosclerosis aórtica y coronaria.